Hallazgos:
Árbol traqueo-bronquial principal permeable. Pulmones adecuadamente insuflados, sin imágenes de condensación. Opacidades reticulares periféricas de predominio basal, en algunas zonas con bronquiectasias por tracción que traducen fibrosis, sin evidencias de panal. Nódulo calcificado subpleural de 7 mm en el segmento superior del LID. Superficies pleurales sin alteraciones. Corazón de tamaño normal. Pericardio sin alteraciones. Calcificaciones parietales aorticas y coronarias. Grandes vasos mediastínicos de trayecto y calibre normales. No se observan linfonodos mediastínicos aumentados de tamaño. Esqueleto torácico sin lesiones.

Impresión diagnóstica:
Sin evidencias macroscópicas de diseminación intratoracica de su en enfermedad pulmonar de base. Enfermedad pulmonar intersticial de predominio cortical con elementos de fibrosis que podría corresponder a una NSIP fibrosa o una manifestación atípica de UIP. Nódulo pulmonar derecho de carácter benigno. Ateromatosis calcica aortica y coronaria.